Informe de TC de tórax

Hallazgos:
Árbol traqueo-bronquial principal permeable. Pulmones adecuadamente insuflados, sin imágenes de condensación. Estabilidad en la mayoría de los múltiples nódulos pulmonares sólidos bilaterales; a modo de ejemplo uno de 9 mm de ubicación perihiliar en la língula (imagen 144) y otro de 12 mm en el segmento basal posterior del lóbulo inferior derecho (imagen 197), sin cambios. Un nódulo que contacta con las superficie diafragmática izquierda se observa de mayor tamaño, medía 12 mm y actualmente 15 mm (im 235). No han aparecido nuevos nódulos. No se identifica derrame pleural ni neumotórax. Corazón de tamaño normal, sin derrame pleural. Calcificaciones coronarias. Grandes vasos mediastínicos de calibre y trayecto normales. Ateromatosis cálcica aórtica y de vasos supraaórticos. No se identifican linfonodos mediastínicos ni axilares aumentado de tamaño. Esqueleto torácico sin lesiones infiltrativas evidentes ni traumáticas. Hernia hiatal con ascenso del cuerpo y fondo gástrico, no complicada. Riñón derecho disminuido de tamaño. Riñón izquierdo con lesiones quísticas de hasta 44 mm. Colecistolitiasis.

Impresión:
Estabilidad de nódulos pulmonares bilaterales, con aumento leve de tamaño de un nódulo basal izquierdo. Ateromatosis aórtica, supraaórtica y coronaria.